Hallazgos: Traquea y bronquios fuentes permeables. Intubación monobronquial derecha. Atelectasia global del pulmón izquierdo. Pulmón derecho sin focos de condensación ni nódulos sospechosos. No se observa derrame pleural ni neumotórax. Grandes vasos mediastínicos de calibre y trayecto conservados. Leve aumento de tamaño de las cavidades cardiacas derechas. Linfonodos mediastínicos de tamaño normal.
Impresión: Intubación monobronquial derecha. Atelectasia global del pulmón izquierdo.